TC de tórax

Hallazgos:
Traquea y bronquios principales permeables. Engrosamiento difuso de las paredes bronquiales, asociado a opacidades finas centrolobulillares, con morfología en árbol en brote, de predominio en lóbulos inferiores, y pequeños focos de consolidación atelectásica en lóbulo inferior izquierdo y língula. Bandas atelectásicas bibasales. Imagen sugerente de una bula subpleural a nivel del seno costofrénico izquierdo. Extensa calcificación de la aorta torácica y moderada de las arterias coronarias. No observo derrame pleural ni pericardíaco. Pequeños nódulos hipodensos tiroideos bilaterales. Pequeña hernia hiatal.

Impresión diagnóstica:
Cambios inflamatorios difusos de la vía aérea, asociado a opacidades de bronquiolitis hacia ambos lóbulos inferiores. Pequeñas consolidaciones en lóbulo inferior izquierdo y língula.